TC de tórax
Hallazgos: Vía aérea principal permeable. Asimetría en el plano de las cuerdas vocales, con engrosamiento nodular de la cuerda izquierda. Pulmones sin imágenes de condensación ni nódulos mayores de 5 mm. Corazón de tamaño normal. Ateromatosis aórtica, coronaria y de vasos supraaórticos. Pleura y pericardio sin alteraciones. Grandes vasos mediastínicos de calibre y trayecto conservado. No se identifica linfonodos mediastínicos aumentados de tamaño. Esqueleto torácico sin lesiones traumáticas ni infiltrativas. Nódulo tiroideo izquierdo hipodenso de 10 mm.
Impresión diagnóstica: Ateromatosis aortica, coronaria y de vasos supraaórticos. Nódulo tiroideo izquierdo.